Tomografía computada de tórax

Hallazgos:
Arbol tráqueo bronquial principal permeable. No se observa focos de condensación ni nódulos sospechosos. Superficies pleurales y pericárdicas sin alteraciones. No se observa derrame pleural. Grandes vasos mediastínicos son de trayecto y calibre normal. La aorta ascendente mide 34 mm y la descendente 26. Tronco de la arteria pulmonar 25 mm. Linfonodos mediastínicos de tamaño normal. Fractura antiguas en arcos costales derechos. Disminución difusa de la densidad hepática, compatible con esteatosis.

Impresión:
TC de tórax sin hallazgos significativos.